Tomografía computada de tórax
Hallazgos: Traquea y bronquios principales permeables. Nódulo en vidrio esmerilado de bordes mal definidos que mide 9 mm ubicado en el segmento posterior del lóbulo superior derecho, con imagen de broncograma en su interior. No hay condensaciones. Pequeña banda atelectásica en el segmento lingular. . No se visualiza linfonodos mediastínicos aumentados de tamaño. Aumento de calibre de arteria pulmonar en su tronco mide 3,9 cm. Corazón de tamaño normal. No hay derrame pericardio.
Impresión: Nódulo pulmonar derecho sospechoso de lesión neoplásica. Tronco arteria pulmonar dilatada.